Tomografía computada de tórax

Hallazgos:
TOT a 8 mm. De de la carina. Árbol tráqueo-bronquial principal permeable. Grandes vasos mediastínicos de trayecto normal. Aumento del diámetro del tronco de la arteria pulmonar, mide hasta 32 mm. Persisten condensaciones atelectasicas de ambas bases pulmonares asociadas a derrame pleural bilateral leve a moderado, mayor a derecha, algo mas significativo en comparación a examen previo. Aumento en el numero de linfonodos mediastínicos, todos menores de 10 mm. De diámetro. Adenopatías paracardiacas anteriores derechas de hasta 9 mm. De diámetro menor. Corazón de tamaño normal. Sonda nasoenteral con extremo distal en cuerpo gástrico.

Impresión diagnóstica:
Condensaciones atelectasicas bi basales asociadas a derrame pleural bilateral leve a moderado, mayor a derecha, algo mas significativo en comparación a examen previo. Adenopatías paracardiacas anteriores derechas. Aumento del diámetro del tronco de la arteria pulmonar.